INFORME DE TC DE TÓRAX
HALLAZGOS: Tráquea y bronquios principales permeables. En el parénquima pulmonar se observa enfermedad intersticial difusa caracterizado por opacidades reticulares de predominio periférico asociado a bronquiectasias y bronquiolectasias por tracción y panalización. Estas alteraciones presentan predominio inferior y distribución parchada. En el pulmón izquierdo se observa algunas áreas de menor de densidad con aspecto de atrapamiento aéreo. Nódulo de 8 mm en el segmento superior del lóbulo inferior izquierdo. Grandes vasos de configuración normal. Ateromatosis aórtica. Aumento del diámetro de la arteria pulmonar principal que alcanza 3,1 cm. Corazón aumentado de tamaño a expensas principalmente de las cavidades izquierdas. No se observan linfonodos hiliares o mediastínicos mayores de 10 mm.
IMPRESIÓN: Hallazgos compatibles con enfermedad pulmonar intersticial difusa, con características de neumonía intersticial usual. Nódulo pulmonar en el lóbulo inferior izquierdo de aspecto tomográfico indeterminado. Ateromatosis aórtica. Cardiomegalia.